Tomografía computada de tórax

Hallazgos:
Se logra adecuado contraste a nivel de arteria pulmonar y ramas segmentarias. No se observan defectos de llene sugerentes de trombos. Arteria pulmonar a nivel de la bifurcación aumentada de diámetro, mide 35mm. Cámaras cardiacas de tamaño normal, sin desviación de septo y con relación VD/VI menor a 1. Árbol tráqueo-bronquial principal permeable. Grandes vasos mediastínicos de trayecto y calibre normal. Pulmones bien insuflados. Presentan múltiples nódulos centrolobulillares en vidrio esmerilado. Nódulo sólido con broncograma aereo, de 9mm en segmento posterior del LSD No se observa derrame pleural. No se observa linfonodos mediastínicos aumentados de tamaño.

Impresión:
Examen negativo para tromboembolismo pulmonar. Las alteraciones descritas a nivel del parenquima pulmonar son sugrentes de un cuadro inflamatorio, infeccioso, parece menos probable una manifestación hemorrágica de su hipertensión pulmonar. Nódulo pulmonar en LSD sin cambios.